TOMOGRAFÍA COMPUTADA DE TÓRAX
HALLAZGOS: Vía aérea principal permeable. No se observa imágenes de condensación. Fenómenos atelectásicos en los lóbulos inferiores. Algunas áreas de atenuación en mosaico en los lóbulos inferiores, inespecíficas. Pequeños nódulos pulmonares bilaterales de hasta 3 mm, algunos de ellos subpleurales. No se observa derrame pleural ni neumotórax. Grandes vasos mediastínicos de trayecto y calibre normales. Corazón de tamaño normal. Pericardio sin alteraciones. Linfonodos mediastínicos de tamaño normal.
IMPRESIÓN DIAGNÓSTICA: Pequeños nódulos pulmonares bilaterales de naturaleza indeterminada.